Informe de TC de tórax
Hallazgos: Árbol traqueo bronquial principal permeable. No se observan focos de condensación. · Nódulo de 3 mm paracisural en el segmento posterior del lóbulo superior derecho. · Nódulo de 2 mm en segmento posterior del lóbulo superior derecho. · Nódulo de 2 mm en segmento lateral del lóbulo medio. · Nódulo de 3 mm en unión de segmentos medial y lateral de lóbulo medio. · Nódulo de 3 mm en segmento basal lateral del lóbulo inferior derecho. · Nódulo de 2 mm en segmento basal lateral del lóbulo inferior derecho. · Nódulo de 4 mm en segmento basal lateral del lóbulo inferior derecho. · Nódulo de 2 mm en segmento anterior del lóbulo superior izquierdo. · Nódulo de 2 mm en segmento lingular superior del lóbulo superior izquierdo. · Nódulo de 3 mm paracisural a nivel del segmento lingular del lóbulo superior izquierdo. · Nódulo de 1 mm en el segmento superior del lóbulo inferior izquierdo. Linfonodos mediastínicos de tamaño conservado. Corazón de tamaño normal. Aorta y arteria pulmonar permeables, de calibre conservado.
Impresión: Pequeños nódulos pulmonares bilaterales de naturaleza indeterminada.